Tomografía computada de tórax

Hallazgos:
La aorta ascendente es de calibre normal, alcanzado 36 mm, presenta calcificación moderada especialmente a nivel de la unión sino-tubular, con escasa calcificación de la porción tubular. El arco aórtico es de calibre conservado, alcanzando 28 mm, presenta calcificación moderada en su tercio medio, especialmente en la pared anterior e inferior. Aorta descendente de calibre normal, con calcificación moderada. Traquea y bronquios centrales permeables, no observo focos de consolidación o masas pulmonares. Cabe consignar que en el tercio distal el esternón presenta estrecho contacto con la pared libre del ventrículo derecho, aunque hay un plano de clivaje adiposo entre dichas estructuras. Calcificación severa de los 3 vasos coronarios. No observo adenopatías mediastínicas.